INFORME DE TC DE TÓRAX
ANTECEDENTES: Insuficiencia respiratoria aguda, sospecha de tromboembolismo pulmonar versus neumonía aspirativa. Se cuenta con examen del 20 octubre de 2019.
HALLAZGOS: Adecuado contraste de la arteria pulmonar y sus ramas, no se observa defectos de llenado que sugieran trombos. Tronco arterial pulmonar de calibre normal. Corazón de tamaño conservado. No se observa derrame pericárdico. Calcificaciones en arterias coronarias. La aorta ascendente mide 39 mm. Calcificaciones parietales aórticas. No se observa derrame pleural. Sonda enteral avanzada a estómago. No se identificaron adenopatías. Vía aérea principal permeable, muy escasas secreciones en el lumen de la tráquea. Tubo traqueal a 33 mm de la carina. Dilatación de la tráquea y de los bronquios fuente, los bronquios lobares y segmentarios también están dilatados, aunque en menor medida. Nódulos centrolobulillares, la mayoría con morfología en "árbol en brote" en el lóbulo inferior derecho, especialmente en los segmentos basales, donde se acompañan de pequeños focos de relleno alveolar, estos hallazgos también son visibles en los segmentos posterior del lóbulo superior derecho, lateral del lóbulo medio y en el lóbulo inferior izquierdo, pero en menor medida. Catéter central yugular izquierdo con extremo en vena cava superior. Fracturas no desplazadas con signos de consolidación en evolución de arcos costales anteriores derechos. Sobredistensión vesicular, sin cambios inflamatorios adyacentes.
IMPRESIÓN: Sin evidencia tromboembolismo pulmonar. Signos de bronquiolitis infecciosa bilateral, con predominio en el lóbulo inferior derecho. Ateromatosis aortocoronaria. Traqueobroncomegalia. Fracturas costales derechas.